Tomografía computada de tórax
Hallazgos: Vía aérea principal permeable. No se observa focos de condensación. Nódulo de 4 mm en el segmento anterior de LSI (imagen 52). Dos nódulos de 3 mm adyacentes a la cisura mayor izquierda (imágenes 73 y 71). No se observa derrame pleural. Grandes vasos del mediastino permeables y de calibre conservado. Corazón de tamaño normal. Linfonodos mediastínicos de tamaño normal. No se observa adenopatías axilares. Nódulo sólido en la región mamaria derecha de 10 mm. Pequeñas imágenes densas y engrosamiento del plano cutáneo en región mamaria derecha. Esqueleto torácico sin lesiones destructivas.
Impresión diagnóstica: Pequeños nódulos pulmonares izquierdos de naturaleza indeterminada.